Tomografía computada de tórax
Descripción de hallazgos: Examen técnicamente adecuado, con buena opacificación de la arteria pulmonar y sus ramas. Defectos de llene compatibles con trombos en ramas para el segmento anterior y apical del LSD, anterior del LSI y subsegmentarias basales del lóbulo inferior derecho. Estos defectos son de ubicación central y dilatan las respectivas arterias, de aspecto agudo. Tronco de la arteria pulmonar de 29 mm de diámetro. Cámaras cardíacas derechas algo aumentadas de tamaño, con relación VD/VI > 1. Restantes grandes vasos del mediastino calibre conservado. No se observa adenopatías mediastínicas. Árbol traqueo-bronquial principal permeable. Divertículo traqueal posterolateral derecho. Foco de condensación y atelectasia peribroncovascular del lóbulo superior izquierdo y lingular. Atelectasias subsegmentarias derechas y basales izquierdas. Mínimo derrame pleural basal izquierdo. Opacidad nodular periférica mal definida de 19 mm en el segmento apical del LII, con tenue vidrio esmerilado periférico. Esqueleto torácico sin lesiones infiltrativas evidentes. Leve acuñamiento de T12. Múltiples imágenes hipovasculares hepáticas, de aspecto quístico. Signos de nefropatía crónica bilateral y quistes renales bilaterales.
Impresión: Tomboembolismo pulmonar agudo segmentaria subsegmentario bilateral. Leve dilatación de cámaras cardíacas derechas. Opacidad nodular del LII, inespecífica, pudiera corresponder a foco de infarto - hemorragia pulmonar. Focos de condensación y atelectasia izquierdos y atelectasias subsegmentarias bilaterales, impresionan en contexto de tromboembolismo pulmonar. Mínimo derrame pleural izquierdo.